TC DE TÓRAX
HALLAZGOS: Vía aérea central permeable. Masa pulmonar central del lóbulo superior derecho, que mide 40 mm de diámetro versus 67 mm en estudio previo. Múltiples nódulos pulmonares bilaterales, en similar cantidad, pero de menor de tamaño, a modo de ejemplo un nódulo del lóbulo superior izquierdo mide 14 mm versus 19 mm estudio previo (imagen 87). Persiste signos de linfangitis en campo pulmonar derecho sin cambios. Han aumentado el derrame pleural bilateral, actualmente de moderada cuantía, no se identifica masa pleural. Oclusión de bronquio del lóbulo inferior izquierdo, por material hipodenso, posiblemente secreciones. Focos de aumento de la densidad parénquima en vidrio esmerilado en lóbulo superior izquierdo posiblemente foco de hemorragia. Lesiones óseas escleróticas que no eran evidentes en estudio previo, pueden corresponder a implantes con fenómenos reparativos.
IMPRESIÓN DIAGNÓSTICA: Disminución de tamaño de la lesión pulmonar primaria, adenopatía hiliares y mediastínicas, y los nódulos pulmonares. Aumento del derrame pleural bilateral, ocupación del bronquio para lóbulo inferior izquierdo que no eran evidentes en estudio previo. Lesiones óseas escleróticas que pueden presentar fenómenos reparativos. Adenopatías hiliares derechas y subcarinales que han disminuido de tamaño, a modo de ejemplo adenopatía subcarinal mide 8 mm, versus 14 mm en estudio previo.